INFORME DE TC DE TÓRAX
DESCRIPCIÓN DE HALLAZGOS: Examen técnicamente adecuado, con buena opacificación de la arteria pulmonar y sus ramas. No se observan defectos de llene en el árbol arterial pulmonar compatibles con trombos. Tronco de la arteria pulmonar de 34 mm de diámetro. Aorta torácica de trayecto y calibre conservado, con extensas placas de ateroma parcialmente calcificadas, que comprometen desde el arco aórtico hasta su segmento más caudal, múltiples de ellas de aspecto vulnerable y algunas ulceradas particularmente en el arco y en la aorta torácica proximal, sin variaciones respecto estudio previo. Actualmente no se identifica hiperdensidad parietal espontánea aórtica ni imágenes compatibles con disección. El resto de los grandes vasos mediastínicos de trayecto calibre conservado. Ateromatosis parcialmente calcificada de vasos supraaórticos. Cámaras cardiacas aumentada de tamaño, a expensas de las cavidades izquierdas. No se observa derrame pericárdico. Extensas calcificaciones de arterias coronarias. No se observan linfonodos mediastínicos mayores a 10 mm. Derrame pleural derecho moderado y leve a izquierda, de similar cuantía. Árbol traqueo-bronquial principal permeable. Persisten los focos de condensación - Atelectasia en los aspectos posteriores de ambos lóbulos inferiores, sin cambios significativos. Las opacidades en vidrio esmerilado del lóbulo superior derecho impresionan de menor extensión y densidad. Engrosamiento septal liso de menor cuantía que en estudio previo, actualmente bibasal. Nódulo tiroideo izquierdo hipodenso de 36 mm, sin cambios. En las porciones visibles cervicales se identifican posibles adenopatías submandibulares bilaterales de centro hipodenso, parcialmente visualizadas. Quistes hepáticos de aspecto simple, sin cambios.
IMPRESIÓN: Examen sin evidencias de tromboembolismo pulmonar ni imágenes sugerentes de disección. Extensa ateromatosis aórtica con múltiples placas vulnerables y algunas de aspecto ulcerado de similares características, sin identificarse actualmente hiperdensidad parietal espontánea. Dilatación del tronco de la arteria pulmonar. Ateromatosis de vasos supraaórticos y calcificaciones coronarias. Cardiomegalia. Focos de condensación - Atelectasia bibasales, sin cambios y opacidades en vidrio esmerilado de menor extensión y densidad. Disminución de los signos de congestión pulmonar. Derrame pleural bilateral moderado a derecha y leve a izquierda, sin cambios. Nódulo tiroideo izquierdo. Posibles adenopatías submandibulares bilaterales, parcialmente visualizadas. Quistes hepáticos aspecto simple.